Tomografía computada de tórax
Descripción de hallazgos: Vía aérea principal permeable. Bronquiectasias cilíndricas en la región basal de los pulmonares, mayores en el lóbulo inferior izquierdo, con algunas impactaciones mucosas. Pulmones sin imágenes de condensación. Nódulo pulmonar sólido de 5 mm ubicado en el segmento basal anterior del LID (imagen 203). Engrosamiento intersticial intralobulillar asociado a opacidades en vidrio esmerilado de ubicación subpleural en los lóbulos inferiores, de predominio en el LID. No se observa panal. Focos parcheados de tenue vidrio esmerilado peribroncovasculares y periféricos en lóbulos superiores. Mínimo enfisema paraseptal. Pleura y pericardio sin alteraciones evidentes. Corazón de tamaño normal. Calcificaciones parietales coronarias. Grandes vasos mediastínicos de trayecto y calibre conservado. El tronco de la arteria pulmonar mide 28 mm. Ateromatosis aórtica y de vasos supraaórticos. No se observa linfonodos mediastínicos aumentados de tamaño. Esqueleto torácico sin lesiones traumáticas ni infiltrativas. Nódulo suprarrenal derecho hipodenso (-15 UH), de 17 mm, compatible con adenoma.
Impresión diagnóstica: Enfermedad pulmonar difusa leve, con predominio de vidrio esmerilado, sin caracteres de especificidad. Bronquiectasias bilaterales. Nódulo pulmonar derecho de naturaleza indeterminada. Tenue vidrio esmerilado en lóbulos superiores, que puede ser de origen inflamatorio. Ateromatosis aórtica, coronaria y de vasos supraaórticos. Adenoma suprarrenal derecho.